Informe de TC de tórax
Descripción de hallazgos: Árbol traqueo bronquial principal permeable. Pulmones sin focos de condensación ni nódulos pulmonares de aspecto sospechoso. Superficies pleurales y pericardio sin lesiones. Corazón de tamaño normal. Grandes vasos mediastínicos de trayecto normal. Tronco de la arteria pulmonar mide 24 mm. No se observa linfonodos mediastínicos mayores de 10 mm. No se observan lesiones traumáticas ni infiltrativas en esqueleto torácico. Se ha retirado el reservorio de quimioterapia.
Impresión: Estudio sin evidencia de diseminación torácica de primario conocido.